TC DE TÓRAX
DESCRIPCIÓN DE HALLAZGOS: Tráquea y bronquios principales permeables. Engrosamiento bilateral de las paredes bronquiales. Condensación de los segmentos basal posterior y basal lateral del lóbulo inferior izquierdo, con algunos signos de disminución de volumen. Mínimo relleno alveolar periférico basal posterior derecho. Extenso enfisema pulmonar paraseptal bilateral de predominio en lóbulos superiores, con algunas bulas en los lóbulos superiores de hasta 5 cm a izquierda. Derrame pleural laminar izquierdo. Leve neumotórax izquierdo. Tubo de pleurostomía ingresando por el tercio medio del hemitórax izquierdo con extremo distal en la región apical posterior ipsilateral. Corazón de tamaño normal.Calcificaciones de arterias coronarias y plano valvular mitral. Grandes vasos mediastínicos de calibre y trayecto normales, con placas ateromatosas calcificadas aórticas y en troncos supraaórticos. Linfonodos mediastínicos menores de 10 mm, algunos de ellos calcificados. Linfonodos paraórticos izquierdos de hasta 5 mm. Mínimo enfisema de partes blandas del hemitórax izquierdo en relación a tubo de pleurostomía.
IMPRESIÓN: Leve neumotórax izquierdo. Enfisema pulmonar buloso. Condensación parcial del lóbulo inferior izquierdo. Derrame pleural laminar izquierdo. Ateromatosis cálcica de la aorta, arterias coronarias y troncos supraaórticos.